TC de tórax
Hallazgos: Similar extensión torácica del rasgo de disección. que inicia distal al origen de la arteria subclavia y se extiende hacia la aorta abdominal. El lumen verdadero se observa permeable en toda su extensión torácica, con moderada compresión en segmento proximal, lo cual no ha variado. Lumen falso permeable en tercios medio y distal de la aorta torácica, con leve trombosis inicial en su aspecto más proximal. Tenue aumento de atenuación del tejido adiposo periaórtico en arco distaly cercano origen de la disección, lo cual se ha mantenido sin cambios. En estudio contrastado tardío no se aprecia realce parietal aórtico significativo. El diámetro máximo segmento comprometido no ha aumentado de calibre significativamente (36,6 mm). Raíz y aorta ascendente de calibre normal, sin alteración parietal significativa.. Troncos supraaórticos permeables, no comprometidos por el rasgo de disección. Leve derrame pleural bilateral, mayor a izquierda, con densidad líquida y sin cambios. Pericardio fino, sin derrame. Corazón de tamaño normal. Árbol bronquial principal permeable. Discreto aumento de densidad del foco en vidrio esmerilado del segmento apical de lóbulo superior derecho. Adenopatía periesofágica de 8 mm, sin cambios. Resto del estudio sin cambios.
Impresión: Control de disección aórtica toracoabdominal, sin cambios en el tórax. Leve derrame pleural bilateral, sin variación significativa. Foco en vidrio esmerilado en segmento apical del LSD de mayor densidad.